Informe de TC de tórax

Hallazgos:
Examen técnicamente adecuado, con buena opacificación de la arteria pulmonar y sus ramas. No se observan defectos de llene en el árbol arterial pulmonar compatibles con trombos. Tronco de la arteria pulmonar de 23 mm de diámetro. Cámaras cardiacas aumentadas de tamaño globalmemnte, con relación VD/VI < 1. Grandes vasos mediastínicos de trayecto y calibre normales. Ateromatosis aortica. No se observan linfonodos mediastínicos aumentados de tamaño. Superficies pleurales y pericardio sin alteraciones. Árbol traqueo-bronquial principal permeable. Pulmones adecuadamente insuflados, sin imágenes de condensación ni nódulos mayores de 4 mm. Esqueleto torácico sin lesiones. Imagen quística renal derecha. Aneurismas saculares parcialemnete calcificacdos esplenicos.

Impresión diagnóstica:
Examen sin evidencias de tromboembolismo pulmonar. Cardiomegalia. Ateromatosis aortica.